Informe de TC de tórax
Hallazgos: Artefacto por movimiento respiratorio y cardíaco. Adecuado contraste de la arteria pulmonar y sus ramas, dilatación y defecto de llenado central en rama subsegmentaria posterior de la arteria pulmonar para el lóbulo inferior izquierdo, compatible con trombo. Tronco de la arteria pulmonar de calibre conservado, mide 27 mm. Corazón de tamaño normal. Masivo derrame pleural derecho, con densidad de agua, no loculado, sin engrosamiento pleural, desplaza totalmente el mediastino hacia la izquierda y determina atelectasia completa de los lóbulos medio e inferior y parcial del lóbulo superior a derecha. No se observa derrame pericárdico ni derrame pleural izquierdo. Tampoco se reconoce adenopatías. Aorta torácica permeable. Hernia hiatal, con fondo y parte del cuerpo gástrico ascendidos al tórax. Dilatación sacular mediastínica posterosuperior derecha con contenido aéreo, impresiona depender del esófago proximal, puede corresponder a un divertículo. Vía aérea central permeable. Focos de vidrio esmerilado periféricos en el pulmón izquierdo, mayores en el lóbulo superior y en el segmento apical del lóbulo superior derecho. Sin lesiones óseas de carácter agresivo.
Impresión diagnóstica: Tromboembolismo pulmonar de aspecto agudo subsegmentario basal izquierdo, sin signos de sobrecarga ventricular derecha. Derrame pleural masivo derecho. Focos de vidrio esmerilado bilaterales, de aspecto inflamatorio, considerar neumonía viral. Hernia hiatal.